Informe de TC de tórax
Descripción de hallazgos: Tráquea y bronquios fuentes permeables. Grandes vasos mediastínicos de calibre y trayecto conservado. En parénquima pulmonar llama la atención múltiples nódulos de hasta 2 cm de diámetro, la mayoría de ellos cavitados y algunos con halo en vidrio esmerilado. Estos no se observaban en estudio previo. Leve enfisema centrolobulillar. Adyacente al segmento posterior del lóbulo superior derecho se observa área de engrosamiento pleural focal homogéneo, de 7 x 3 cm. Actualmente se asocia a derrame pleural bilateral, mayor a derecha. En relación a estudio previo ha aumentado en número y tamaño los linfonodos mediastínicos alcanzando el mayor de ellos los 2,4 cm y en localización subcarinal. Además se observa linfonodos paracardíacos en relación a cadena mamaria interna derecha y retrocrurales. En ventana ósea no se observan lesiones.
Impresión: Los nódulos pulmonares observados en parénquima son sugerentes de una aspergilosis angioinvasiva. Enfermedad linfoproliferativa con aumento de las adenopatías observadas en estudio previo. Lesión pleural sin cambios. Derrame pleural bilateral moderado, no observado en estudio previo.